INFORME DE TC DE TÓRAX
DESCRIPCIÓN DE HALLAZGOS: Examen limitado por artefacto de movimiento. Árbol traqueo-bronquial principal permeable. Tubo traqueal con extremo distal a 30 mm de la carina. Mínimo enfisema pulmonar centrolobulillar. No se identifica imágenes de condensación ni nódulos sospechosos. Atelectasias pasivas de ambos lóbulos inferiores. Progresión del derrame pleural bilateral, actualmente de moderada cuantía, mayor derecha, con algunos lóculos. También se identifica contenido hiperdenso en el aspecto más declive del derrame derecho, que no realza tras administración del medio contraste, hallazgo sugerente de restos hemáticos. Persiste el defecto de llene central en la rama arterial para el segmento basal posterior del lóbulo inferior derecho, compatible con trombo descrito en estudio previo. Tronco de la arteria pulmonar persiste dilatado, mide 35 mm de diámetro, sin cambios significativos. Leve cardiomegalia de predominio atrial, con relación VD/VI < 1. Pericardio sin alteraciones. Grandes vasos mediastínicos sin alteraciones. Arterias bronquiales de calibre conservado. Catéter venoso central con extremo distal en vena cava superior. Ateromatosis aórtica, coronaria y de vasos supraaórticos, sin cambios significativos. No se observa linfonodos mediastínicos aumentados de tamaño. Tubo pleural ingresando por la pared costal derecha con extremo distal basal ipsilateral. Cambios inflamatorios del tejido celular subcutáneo de la pared costal derecha en relación al ingreso el tubo de drenaje pleural. Ya no se reconoce el enfisema de las partes blandas. Focos escleróticos de bordes bien definidos, ubicados en los cuerpos vertebrales C4, T4, T5, T7 y T8.
IMPRESIÓN: Tromboembolismo pulmonar derecho ya conocido, de aspecto reciente, sin signos de sobrecarga ventricular. Dilatación del tronco de la arteria pulmonar, hallazgos sugerentes de hipertensión pulmonar. Leve cardiomegalia. Mínimo enfisema pulmonar centrolobulillar. Moderado derrame pleural bilateral, mayor derecha, este último con algunos lóculos y con contenido hemático. Atelectasias pasivas de ambos lóbulos inferiores. Focos escleróticos en los cuerpos vertebrales descritos, de carácter indeterminado. Ateromatosis calcificada aorto-coronaria.